TOMOGRAFÍA COMPUTADA DE TÓRAX

HALLAZGOS:
Vía aérea principal permeable. No se observa focos de condensación ni nódulos pulmonares sospechosos. Pequeño nódulo calcificado en el segmento apical del lóbulo superior derecho, benigno. Nódulo de 4 mm poligonal en el segmento apical del lóbulo superior derecho (imagen 92), que estaba presente en cortes de tórax de tomografía de cuello de 2015, de aspecto no agresivo. No se observa derrame pleural. Superficie pleural lisa. Grandes vasos del mediastino calibre normal. Calcificaciones parietales aórticas. Corazón de tamaño normal, sin derrame pericárdico. No se identifica adenopatías mediastínicas ni hiliares. Esqueleto torácico sin lesiones infiltrativas. Nódulo tiroideo izquierdo con una pequeña calcificación, de 10 mm.

IMPRESIÓN:
Ateromatosis aórtica. Nódulo tiroideo izquierdo.